TC de tórax

Hallazgos:
Se obtiene buena opacificación del tronco arterial pulmonar y de sus ramas principales. En control actual se ha agregado un defecto de llene central y oclusivo para la rama del segmento lateral del LM, compatible con un trombo de aspecto agudo. Tronco de la arteria pulmonar de 25 mm. Cámaras cardíacas de tamaño conservado, con adecuada relación del VD y VI. No se observa derrame pericárdico. Leve derrame pleural derecho, que no ha variado significativamente. Linfonodos mediastínicos sin cambios. Grandes vasos mediastínicos de calibre conservado. Placas edematosas calcificadas aórticas. Vía aérea central principal permeable. Engrosamiento bronquial difuso bilateral. Marcada diminución de volumen de ambos lóbulos inferiores y signos de enfermedad pulmonar difusa conocida, sin cambios. Han disminuido en parte las Imágenes de relleno alveolar y atelectasias en segmentos basales posteriores, así como las opacidades centrolobulillares en el aspecto anterior del lóbulo superior derecho, lóbulo medio y língula. Resolución casi completa de la opacidad nodular en vidrio esmerilado del segmento posterior del lóbulo superior derecho, que dado su evolución sugiere también un origen inflamatorio infeccioso. Fracturas de cuerpos vertebrales dorsales sin cambios. Pequeña hernia hiatal y leve dilatación del esófago torácico.

Impresión:
En control actual se ha agregado tromboembolismo pulmonar segmentario en rama lateral del lóbulo medio de aspecto agudo, sin signos de sobrecarga de ventricular derecha. Enfermedad pulmonar difusa fibrosante conocida, sin cambios significativos. Disminución de los focos de condensación y relleno alveolar así como las opacidades nodulares de aspecto inflamatorio - infeccioso. Leve derrame de pleural derecho, sin cambios. Resto sin nuevos hallazgos.